TC DE TÓRAX
DESCRIPCIÓN DE HALLAZGOS: Aumento difuso del tamaño de la glándula tiroides, de aspecto nodular, con un nódulo hiperdenso mejor definido en la región inferior izquierda de 3.6 cm. de diámetro. Disminución de diámetro transversal de la tráquea secundario a bocio. Bronquios permeables y de calibre conservado. Parénquima pulmonar de estructura normal, sin focos de condensación ni nódulos mayores de 3 mm. Bandas atelectásicas subsegmentarias bilaterales, mayor en el segmento lingular inferior. No se observa derrame pleural. Grandes vasos de trayecto y calibre conservado. Arterio-esclerosis aórtica y de arterias coronarias. Corazón de tamaño normal. Pericardio sin alteraciones. Linfonodos hiliares y mediastínicos normales. Nódulo suprarrenal izquierdo de 16 mm. compatible con un pequeño adenoma.
IMPRESIÓN DIAGNÓSTICA: Bandas atelectásicas bilaterales. Arterio-esclerosis aórtica y coronaria. Bocio nodular con disminución del diámetro de la tráquea superior.